Informe de TC de tórax
Hallazgos: Examen técnicamente adecuado, con buena opacificación de la arteria pulmonar y sus ramas principales. No se observan defectos de llene en la arteria pulmonar ni en sus ramas principales. Tronco de la arteria pulmonar de calibre normal, mide 24 mm de diámetro. Cámaras cardiacas de tamaño conservado, con relación VD/VI menor a 1. Aorta torácica y vasos supraaórticos, de trayecto y calibre conservado. Superficie pleural sin alteraciones. Derrame pleural leve a izquierda. No se observa derrame pleural a izquierda. No se observan linfonodos mediastínicos aumentados de tamaño. Árbol traqueo-bronquial principal permeable. Focos en vidrio esmerilado y atelectasias lineales bibasales subpleurales. Mínimo engrosamiento del insterticio interlobulillar. No se observan nódulos pulmonares mayores de 4 mm de diámetro. Esqueleto torácico sin lesiones traumáticas ni infiltrativas evidentes. Incidentalmente se observa presencia de líquido libre intraabdominal, subdiafragmatico, periesplenico.
Impresión: Examen sin evidencias de tromboembolismo pulmonar. Derrame pleural izquierdo. Mínimos signos de edema pulmonar Liquido libre subdifragmatico-periesplenico.